Hallazgos:
Tráquea y bronquios principales permeables. Estructuras vasculares mediastínicas de trayecto y calibre normales. Aumento de grosor de las paredes bronquiales. Tenues densidades centrolobulillares en el lóbulo superior derecho, segmento medial del lóbulo medio y ambos lóbulos inferiores. Banda atelectásica en el segmento basal posterior del lóbulo inferior izquierdo. Adenopatías hiliares derechas de hasta 10 mm en el eje menor. Corazón de tamaño normal. Pericardio fino. No se observa derrame pleural.

Impresión:
Los hallazgos descritos son compatible con cuadro infeccioso pulmonar multifocal